TC de tórax
Hallazgos: Árbol tráqueo-bronquial principal permeable. Grandes vasos mediastínicos de trayecto y calibre normales. La aorta ascendente mide 25mm y su porción descendente mide 22mm. El tronco de la arteria pulmonar mide 21mm. Pulmones bien insuflados, sin imágenes de condensación. Bronquiectasias cilíndricas con impactación mucosa en lóbulo medio y língula sin cambios significativos respecto de examen previo. No se observa derrame pleural. No se observa linfonodos mediastínicos aumentados de tamaño. Corazón de tamaño normal. Reservorio de quimioterapia con catéter con extremo distal en aurícula derecha.
Impresión diagnóstica: Examen sin cambios significativos respecto de exámenes previos.